Informe de TC de tórax
Descripción de hallazgos: Árbol traqueo bronquial principal permeable. Nodulos pulmonares sin cambios con respecto a examen previo. Persiste el derrame pleural loculado a izquierda, pero en menor magnitud, particularmente en la base, lo que ha permitido una mejor expansión del lóbulo inferior. Persiste el engrosamiento septal y del intersticio axial en el pulmón izquierdo. La masa del lobulo inferior izquierdo ha disminuido de tamaño, mide aproximadamente 2,6 cm en el eje mayor. Adenopatías mediastínicas en la ventana aortopulmonar y paratraqueales izquierdas disminuidas de tamaño con respecto a examen previo. Miden hasta 10 mm de diámetro menor. Grandes vasos mediastínicos de calibre conservado, permeables. Corazón de tamaño normal.
Impresión: Nódulos pulmonares derechos y compromiso del intersticio axial y periferico del pulmon izquierdo sin cambios con respecto a examen previo. Derrame pleural loculado a izquierda de menor cuantía con respecto a examen previo. Disminución de tamaño de la masa pulmonar.